Antecedente de mesotelioma derecho. Hallazgos. Se obtiene contraste adecuado de la arteria pulmonar y ramas hasta nivel segmentario. Tronco de la arteria pulmonar de calibre normal No se identifican defectos de llene sugerentes de trombo. Cámaras cardíacas de tamaño normal. Relación VD VI menor a 1. Engrosamientos pleurales nodulares de patología conocida. Leve derrame pleural en los senos costofrénicos posteriores. Nódulos tiroideos sin cambios.
Impresión diagnóstica: Sin evidencia de tromboembolia pulmonar